Informe de TC de tórax
Hallazgos: Tráquea y bronquios permeables, de calibre normal. Parénquima pulmonar sin focos de condensación ni nódulos. Reticulado subpleural en la periferia del LM y LSD con aspecto sacuelar actínico. No se observa derrame pleural. Grandes vasos del mediastino de trayecto y calibre normal. Placas de calcio en la pared aórtica, troncos supraaórticos y arterias coronarias. Corazón de tamaño normal. No se observan linfonodos hiliares o mediastínicos aumentados de tamaño. Lóbulo tiroideo izquierdo levemente aumentado de tamaño. Mastectomía parcial derecha y cambios secundarios a linfadenectomía axilar.
Impresión: Leve secuelas de neumonitis actínica derecha. Cambios postquirúrgicos en la mama y región axilar derecha.